Informe de TC de tórax
Descripción de hallazgos: Traquea y bronquios principales de calibre conservado y permeables. Aorta, tronco de arteria pulmonar y vasos supraaórticos de calibre conservado. Corazón de tamaño normal No se observan linfonodos mediastínicos aumentados de tamaño. Esófago torácico sin alteraciones. Pequeñas de ateromatosis cálcica en la aorta descendente. Parénquima pulmonar de adecuada densidad. Opacidad lineal, no nodular en plano cisural derecho Pequeño nodulo de 3 mm en el segmento lateral del lóbulo medio. No se observa derrame pleural ni neumotórax.
Impresión: Pequeño nodulo en el segmento lateral del lóbulo medio de naturaleza indeterminada